Hallazgos: Artefacto por movimiento respiratorio y adquisición en espiración. Adecuado contraste de la arteria pulmonar y sus ramas principales. No se observa defectos de llene sugerentes de trombos. El tronco arteria pulmonar es de calibre normal, mide 29 mm. Corazón de tamaño normal, no se observa derrame pericárdico. Calcificaciones coronarias. Aorta torácica permeable y de calibre conservado, sin flap de disección. Placas de ateroma calcificadas en la pared aórtica y en el origen de los troncos supraaórticos. No se observa adenopatías mediastínicas. Linfonodo hiliar derecho de 17 mm. No se identifica derrame pleural. Sonda enteral avanzada a estómago. Catéter yugular derecho con extremo distal en vena cava superior. Vía aérea principal permeable. No se observa focos de condensación. Opacidades reticulares y lineales de predominio periférico y a derecha, asociadas a vidrio esmerilado y aisladas bronquiolectasias por tracción. No se observa panal. Mínimo enfisema pulmonar de predominio paraseptal. Esqueleto torácico sin lesiones infiltrativas. Glándula tiroides aumentada de tamaño, con nódulos bilaterales, comprime discretamente la tráquea superior.
Impresión diagnóstica: Sin evidencias de tromboembolismo pulmonar. Enfermedad pulmonar difusa, con algunos elementos de fibrosis, sin caracteres de especificidad. Adenopatía hiliar derecha, inespecífica. Ateromatosis aortocoronaria. Leve enfisema pulmonar. Bocio nodular.